Hallazgos:
El árbol traqueobronquial principal se observa permeable. Las estructuras vasculares mediastínicas no presentan alteraciones. Cámaras cardiacas de tamaño normal. No se observa linfonodos mediastínicos aumentados de tamaño. No se identifican nódulos pulmonares ni imágenes de compromiso intersticial. No se observa derrame ni placas de engrosamiento pleural.